TC de tórax
Descripción de hallazgos: Vía aérea principal permeable. Atelectasia completa del lóbulo inferior izquierdo. Derrame pleural derecho leve e izquierdo moderado, con densidad de agua y sin signos de loculación. Cambios cicatriciales pleuropulmonares anteriores en el lóbulo superior derecho. No se observa focos de condensación. Leve enfisema centrolobulillar. Algunos nódulos pulmonares y subpleurales sólidos bilaterales en los lóbulos superiores de hasta 4 mm en el lóbulo superior izquierdo. Grandes vasos mediastínicos de calibre conservado. Calcificaciones parietales aórticas y en el origen de los troncos supraaórticos. Corazón de tamaño normal. Calcificaciones coronarias. No se observa derrame pericárdico. Pequeña hernia hiatal por deslizamiento. Escasas burbujas de gas adyacentes al fondo gástrico a nivel del hiato esofágico que ascienden desde el abdomen. No se observa adenopatías. No se identifica lesiones óseas destructivas.
Impresión: Derrame pleural moderado izquierda y leve a derecha. Atelectasia lobar inferior izquierda. Ateromatosis aortocoronaria. Pequeña hernia hiatal. Nódulos pulmonares bilaterales de naturaleza indeterminada. Enfisema pulmonar leve.